TC de tórax
Antecedentes clínicos: Absceso axilar derecho.
Hallazgos: Vía aérea principal permeable. No se observan imágenes de condensación. Ni nódulos pulmonares mayores 5 mm de diámetro. Corazón de tamaño normal. Superficies pleurales y pericardio sin alteraciones. Grandes vasos mediastínicos de calibre y trayecto normal. Tronco de la arteria pulmonar de 27 mm de diámetro. Ateromatosis aortico-coronaria No se observan linfonodos mediastínicos aumentado de tamaño. Espondilosis dorsal. No se observan lesiones óseas traumáticas ni destructivas en el esqueleto torácico. En la zona axilar derecha se observa un defecto de partes blandas, con aumento de la atenuación del tejido adiposo adyacente y con contenido hidroaéreo con una pared que realza con contraste, configurando una colección residual en la zona axilar que mide 22 x 18 x 30 en sus diámetros anteroposterior, transversal y longitudinal, no contacta el paquete vasculonervioso subclavio- axilar. Linfonodo axilar derecho aumentada tamaño de 15 mm.
Impresión: Cambios postquirúrgicos axilares derechos, Colección residual según lo descrito. Adenopatía axilar derecha reactiva. Ateromatosis aorto-coronaria.